INFORME DE TC DE TÓRAX

HALLAZGOS:
Arbol traqueo bronquial principal permeable. Imágenes aisladas de enfisema centro lobulillar en ambos pulmones. También se observa algunas bronquiectasias cilíndricas y varicosas aisladas en el segmento superior del lóbulo inferior derecho y segmento anterior del lóbulo superior de ese lado. Finas bandas de aspecto cicatricial en segmentos basales de ambos lóbulos inferiores, asociadas a bronquiectasias por tracción. No se observa foco de condensación. Las estructuras vasculares mediastínicas se observan de trayecto y calibre normales. No se observa linfonodos mediastínicos aumentados de tamaño. Cámaras cardiacas de tamaño normal.

IMPRESIÓN DIAGNÓSTICA:
Escasas imágenes de enfisema y bronquiectasias aisladas.